Hallazgos:
Vía aérea principal permeable. Múltiples focos de condensación y vidrio esmerilado parcheados en todo los lóbulos pulmonares de predominio periférico y en lóbulos inferiores. No se identifican nódulos sospechosos. Sin derrame pleural ni neumotórax. Corazón de tamaño normal, no se identifica derrame pericárdico. Grandes vasos mediastínicos de calibre normal. Ateromatosis aortica. No se identifican adenopatías mediastínicas. Contenido denso en la vesícula, sugerentes de litiasis.

Impresión diagnóstica:
Neumonía multifocal con patrón altamente sugerente de COVID-19.